Informe de TC de tórax

Hallazgos:
Árbol traqueo-bronquial principal permeable. Se ha resuelto el engrosamiento intersticial difuso bilateral, también los focos de relleno alveolar y el derrame pleural bilateral. No se identifica focos de condensación ni nódulos sospechosos. Pericardio sin alteraciones. Corazón de tamaño normal. Grandes vasos mediastínicos de trayecto y calibre normales. No se observa linfonodos mediastínicos aumentados de tamaño. Presencia de escaso tejido tímico en mediastino anterior. Esqueleto torácico sin lesiones. Pequeño nódulo de 6 mm en el lóbulo tiroideo izquierdo, sin cambios.

Impresión:
Pequeño nódulo tiroideo izquierdo. Resto del examen sin hallazgos patológicos.